Hallazgos: Presencia de marcado artefacto de movimiento lo cual deteriora la calidad imagen. En éstas condiciones: Tráquea y bronquios principales permeables. Extensa condensación del segmento ápico posterior de lóbulo superior izquierdo, asociado a atelectasia pasiva a este nivel. Derrame pleural laminar izquierdo. Corazón de tamaño normal. No visualizado derrame pericárdico. Ateromatosis cálcica aorto-coronaria. Tronco de la arteria pulmonar de calibre normal, mide 28 mm. Linfonodos mediastínicos aumentados de tamaño, a modo ejemplo el paratraqueal derecho miden 10 mm. Esqueleto torácico sin lesiones de aspecto agresivo. Granuloma calcificado esplénico.
Impresión diagnóstica: Foco de condensación en el lóbulo superior e izquierdo. Derrame pleural laminar izquierdo. Ateromatosis cálcica aorto coronaria.